TC de tórax

Hallazgos:
Árbol traqueo-bronquial principal permeable. algunas imágenes de impactación mucosa bronquial. No se observan focos de condensación. Nódulos en vidrio esmerilado de 5 y 6 mm en segmento posterior de lóbulo superior derecho (imagen 84 y 103 respectivamente). Nódulo de 3 mm en segmento anterior de lóbulo superior izquierdo (imagen 109) Nódulo de 4 mm en segmento ápico posterior de lóbulo superior izquierdo (imagen 131). Nódulos de 3 y 5 mm en segmento basal posterior del lóbulo inferior derecho (imagen 211 y 197 respectivamente). Nódulos de 4 mm en segmento basal lateral del lóbulo inferior izquierdo (imagen 196 y 220 ). Superficies pleurales y pericardio sin alteraciones. Corazón de tamaño normal. Grandes vasos mediastínicos de trayecto y calibre normales. No se observa linfonodos mediastínicos aumentados de tamaño. Esqueleto torácico sin lesiones traumáticas ni destructivas.

Impresión diagnóstica:
Nódulos en vidrio esmerilado en el lóbulo superior derecho, posiblemente de naturaleza inflamatoria. Se sugiere control con tomografía en tres meses. Nódulos pulmonares bilaterales de naturaleza indeterminada.